TC de tórax

Descripción de hallazgos:
Árbol tráqueo-bronquial principal permeable. Grandes vasos mediastínicos de trayecto y calibre normal. Pulmones bien insuflados, sin imágenes de condensación ni nódulos. Opacidad en banda de aspecto atelectásico en lóbulo inferior izquierdo. No se observa derrame pleural. Se observan algunos linfonodos mediastínicos menores de 10 mm en su diámetro menor. Corazón de tamaño normal. Cambios degenerativos de columna dorsal.

Impresión:
Examen sin hallazgos de lesiones óseas en parrilla costal. Banda atelectásica basal izquierda.